TC de tórax

Hallazgos:
Árbol tráqueo-bronquial principal permeable. Grandes vasos mediastínicos de trayecto y calibre normal. No se observa focos de condensación. Gruesos osteofitos laterales derechos en vértebras dorsales, generando fenómenos de fibrosis en el parénquima pulmonar adyacente con algunas bronquiectasias por tracción. No se observa derrame pleural. No se observa linfonodos mediastínicos aumentados de tamaño. Corazón de tamaño normal.

Impresión:
Examen sin hallazgos patológicos significativos